TOMOGRAFÍA COMPUTADA DE TÓRAX
HALLAZGOS: Examen técnicamente adecuado, con buena opacificación de la arteria pulmonar y sus ramas. No se observan defectos de llene en el árbol arterial pulmonar compatibles con trombos. Tronco de la arteria pulmonar de 28 mm de diámetro. Cardiomegalia con cámaras de tamaño conservado, con relación VD/VI < 1. No se observa derrame pericárdico. Reflujo de contraste hacia vena cava inferior y hepáticas. Aorta de calibre normal con leve ateromatosis aórtica calcificada. Grandes vasos mediastínicos sin alteraciones. No se observan linfonodos mediastínicos aumentados de tamaño. Árbol traqueo-bronquial principal permeable. Con engrosamiento bronquial bilateral difuso, más marcado en los segmentos del lóbulo inferior derecho. Engrosamiento septal liso bilateral y simétrico, predominantemente en lóbulos superiores. Nódulos centrolobulillares bilaterales de predominio subpleural bibasal. Dos pequeños focos de condensación en el lóbulo superior derecho, uno de ellos asociado a bronquiectasias. Moderado derrame pleural derecho con signos de organización. Derrame laminar izquierdo. Esqueleto torácico sin fracturas actuales evidentes.
IMPRESIÓN: Examen sin evidencias de tromboembolismo pulmonar. Pequeños focos de condensación en el lóbulo superior derecho, de aspecto inflamatorio - Infeccioso. Engrosamiento septal liso bilateral de aspecto congestivo. Derrame pleural bilateral, moderado a derecha con signos de organización. Nódulos centrolobulillares de predominio bibasal, lo que puede estar en contexto de enfermedad pulmonar intersticial asociada al tabaco. Engrosamiento bronquial difuso, inespecífico. Leve ateromatosis cálcica aórtica.